TOMOGRAFÍA COMPUTADA DE TÓRAX

HALLAZGOS:
Examen técnicamente adecuado, con buena opacificación de la arteria pulmonar y sus ramas. No se observan defectos de llene en el árbol arterial pulmonar compatibles con trombos. Tronco de la arteria pulmonar de 26 mm de diámetro. Cámaras cardiacas de tamaño conservado, con relación VD/VI < 1. Grandes vasos mediastínicos de calibre y trayecto conservados, con placas de ateromas calcificadas en el arco aórtico, origen de los vasos supraaórticos y en las arterias coronarias. Adenopatías subcarinales e hiliares bilaterales, de hasta 14 mm a derecha. Derrame pleural bilateral, moderado a derecha y laminar a izquierda. Superficie pericárdica sin alteraciones. Árbol traqueo-bronquial principal permeable, con engrosamiento difuso de sus paredes y secreciones en la tráquea y bronquio fuente derecho. Lesión masiforme en el segmento superior de la língula, de 30 x 27 mm, que determina una amputación del bronquio segmentario a ese nivel de, asociado a incontables opacidades nodulares bilaterales de distribución miliar, que comprometen predominantemente ambos lóbulos superiores y lóbulo medio. Engrosamiento septal en ambos lóbulos inferiores. Múltiples lesiones osteolíticas ovaladas que comprometen cuerpos vertebrales y elementos posteriores dorsales y lumbares visibles, cuerpo y manubrio del esternón y arcos costales forma bilateral, algunos conformados por densidad de partes blandas, de carácter agresivo. Ascenso de la unión esofagogástrica y parte del fondo y cuerpo gástrico, conformando una hernia hiatal. Vesícula con calcificaciones parietales.

IMPRESIÓN:
Examen sin evidencias de tromboembolismo pulmonar. Lesión masiforme de aspecto neoplásico en el segmento superior de la língula. Opacidades nodulares bilaterales difusas de distribución miliar, asociado a adenopatías mediastínicas y lesiones osteolíticas, hallazgos que pueden estar en el contexto de diseminación hematógena secundaria. Parece menos probable infección por TBC. Derrame pleural bilateral, moderado a derecha y laminar a izquierda. Hernia hiatal. Calcificaciones en la vesícula. Se sugiere estudiar dirigidamente.